Informe de TC de tórax

Hallazgos:
Árbol traqueo-bronquial principal permeable, de paredes finas. Aumento difuso de tamaño de la tiroides, mayor en lóbulo derecho. No se observa imágenes de condensación. Fino patrón reticular subpleural en los lóbulos inferiores, mayor a derecha asociado a tenue vidrio esmerilado de distribución parcheada. No se observa panal. Foco de enfisemana paraseptal en lóbulos superiores. En LSD se observa dos nódulos de 4mm en contacto con la cisura mayor (imagen 186 y 191). En LMD nódulo de 8mm en contacto con pleura viceral (imagen 236). En LID se observan dos nódulos de 9mm y 19 mm (imagen 225 y 257), este último presenta algunas calcificaciones periféricas. El LII presenta dos nódulos en contacto con la cisura oblicua de 5 y 8 mm (imagen 191 y 195), y otro de 5 mm (imagen 201) en el segmento superior. Delgadas bandas atelectásicas bibasales. Superficies pleurales y pericardio sin alteraciones. Corazón de tamaño normal. Ateromatosis coronaria y calcificaciones de la válvula aortica. Grandes vasos mediastínicos de trayecto normal. Aorta ascendente y arteria pulmonar dilatadas, la aorta ascendente mide 44 mm y el tronco pulmonar 36 mm. Placas parietales calcificadas de la aorta en todos sus segmentos visibles, en tronco arterial braquiocefálico y ambas arterias subclavias. No se observa adenopatías mediastínicas. Esqueleto torácico sin lesiones.

Impresión diagnóstica:
Nódulos pulmonares bilaterales, de naturaleza indeterminada. Signos iniciales de enfermedad pulmonar intersticial. Aorta ascendente y tronco principal de la arteria pulmonar dilatados. Ateromatosis aorto-coronaria y de troncos supraórticos. Bocio difuso.